Informe de TC de tórax
Descripción de hallazgos: Aorta torácica de calibre y trayecto conservados en todos sus segmentos con placas ateroma parcialmente calcificados del arco aórtico, vasos supraaórticos, arterias coronarias y aorta descendente. Se identifica el aneurisma aórtico infrarrenal conocido, de 34 mm de diámetro anteroposterior, con su pared parcialmente calcificada, persiste discontinuidad de las calcificaciones parietales y no observando plano graso entre el aneurisma y el cuerpo vertebral adyacente. Medidas de la aorta: Segmento Medida (mm) Anillo valvular aórtico 23 Porción sinusal 39 Unión sino-tubular 31 Aorta ascendente proximal 35 Aorta ascendente distal 36 Arco aórtico transverso 30 Arco aórtico distal 32 Istmo 29 Aorta descendente 30 Aorta a la altura del tronco celíaco 29 Aorta a la altura de la arteria mesentérica superior 28 Aorta a la altura de las arterias renales 27 Tronco de la arteria pulmonar de 26 mm de diámetro. Corazón de tamaño normal. Linfonodos mediastínicos de tamaño normal. Superficies pleurales y pericardio sin alteraciones. Árbol traqueo-bronquial principal permeable. No se observa imágenes de condensación ni nódulos mayores de 6 mm. Esqueleto torácico sin lesiones de aspecto agresivo. Espondilosis dorsal. Ancla en cabeza humeral derecha.
Impresión diagnóstica: Aneurisma aórtico abdominal infrarrenal conocido, persistiendo algunos signos de inestabilidad - ruptura inminente. Extensa enfermedad ateromatosa aortocoronaria y de vasos supraaórticos.